TC de tórax

Hallazgos:
Árbol traqueo-bronquial principal permeable. El parénquima pulmonar presenta mayoritariamente retículo y broquiolectasias por tracción bilaterales con gradiente apicobasal, con escasas áreas en vidrio esmerilado y sin presencia de panal. Dos quistes aéreos izquierdos aislados de hasta 25 mm. No se observan focos de condensación, micronódulos o signos sugerentes de atrapamiento aéreo. No se observa derrame pleural. Corazón de tamaño normal. Calcificaciones pericárdicas. Dilatación del tronco de la arteria pulmonar de hasta 42 mm con extensión a la arteria pulmonar derecha. Ateromatosis cálcica aorto-coronaria. No se observan linfonodos mediastínicos aumentados de tamaño. Lipomatosis mediastínica. Esqueleto torácico sin lesiones traumáticas ni infiltrativas evidentes. Hernia hiatal por deslizamiento.

Impresión:
Imágenes concordantes con patrón UIP. Dilatación del tronco de la arteria pulmonar. Ateromatosis cálcica aorto-coronaria. Hernia hiatal por deslizamiento.